TC de tórax
Descripción de hallazgos: Árbol tráqueo-bronquial principal permeable. Tubo endotraqueal cuyo extremo distal se encuentra a 7,1cm de la carina. Grandes vasos mediastínicos de trayecto y calibre normal. Con placas ateromatosas calcificadas en arco aórtico. Catéteres venosos centrales, el izquierdo con su extremo distal a nivel de la vena braquicefálica izquierda, el derecho con su extremo distal en vena cava superior, y un catéter tipo Swan Ganz con su extremo en arteria pulmonar derecha. Pulmones hipoinsuflados. Condensación atelectásica en segmentos basales posteriores bilateral. Derrame pleural moderado bilateral. Opacidades centrolobulillares en el segmento posterior del LSD que puede corresponder a bronquiolitis infecciosa No se observa linfonodos mediastínicos aumentados de tamaño. Corazón de tamaño normal. Sonda enteral con extremo distal a nivel del esófago distal.
Impresión diagnóstica: Condensación atelectásica en segmentos basales posteriores bilateral. Moderado derrame pleural bilateral